Descripción de hallazgos:
Gran enfisema buloso comprometiendo fundamentalmente la mitad inferior de ambos hemitórax. Numerosas lesiones nodulares pulmonares bilaterales, la mayor de aproximadamente 16 mm de diámetro, en el lóbulo inferior derecho. Foco de condensación en ambos lóbulos inferiores. Derrame pleural a derecha laminar. El árbol traqueo bronquial principal se observa permeable. No se observa linfonodos mediastínicos aumentado de tamaño.

Impresión diagnóstica:
Enfisema buloso. Nódulos pulmonares bilaterales compatibles con metastasis.